TC de tórax
Descripción de hallazgos: Tráquea y bronquios principales permeables. No se identifican imágenes de condensación ni nódulos pulmonares de aspecto sospechoso. Opacidad nodular de 3 mm en segmento anterior de lóbulo superior derecho (imagen 146) con aspecto de linfonodo intrapulmonar y nódulo calcificado subpleural basal izquierdo de 3 mm, benigno. Finas bandas atelectásicas en lóbulo medio y língula. Corazón de tamaño normal. Superficies pleurales y pericardio sin alteraciones. Grandes vasos mediastínicos de calibre y trayecto normales. No se identifican linfonodos mediastínicos mayores de 10mm. Imágenes focales de aumento densidad en mediastino anterior, que pueden corresponder a remanente tímico o pequeños linfonodos, inespecíficos. Esqueleto torácico sin lesiones agresivas. Esternón y apéndice xifoides sin alteraciones significativas. Discreto engrosamiento nodular del plano cutáneo en región torácica anterior. Esteatosis hepática.
Impresión: Estudio torácico sin hallazgos patológicos significativos. Discreto engrosamiento nodular del plano cutáneo en región torácica anterior, inespecifico. Esteatosis hepática.